Tomografía computada de tórax

Hallazgos:
Tráquea y bronquios principales permeables. No se observa imágenes de condensación. Signos de lobectomía superior derecha. Pequeños nódulos pulmonares periféricos bilaterales de hasta 4 mm, sin cambios. No se observa aparición de nuevos nódulos. No se identifica derrame pleural ni neumotórax. Superficies pleurales y pericardio sin alteraciones. Corazón de tamaño normal. Grandes vasos mediastínicos de trayecto y calibre conservados. No se observa adenopatías mediastínicas ni hiliares. Esqueleto torácico sin lesiones traumáticas ni destructivas. Cambios degenerativos en columna dorsal. Reservorio de quimioterapia con reservorio en la región pectoral izquierda con extremo distal en tronco venoso braquiocefálico izquierdo.

Impresión:
Pequeños nódulos pulmonares bilaterales de naturaleza indeterminada, sin cambios.